Informe de TC de tórax
Hallazgos: Árbol traqueo-bronquial principal permeable. No se observa imágenes de condensación ni nódulos sospechosos. Bandas atelectásicas y lóbulos inferiores. Pequeño quiste aéreo pared fina en el segmento basal lateral del lóbulo inferior derecho, inespecífico. Superficies pleurales y pericardio sin alteraciones. Corazón de tamaño normal. Grandes vasos mediastínicos de trayecto y calibre conservado. No se observan linfonodos mediastínicos aumentado de tamaño. Esqueleto torácico sin evidencia de lesiones infiltrativas.
Impresión: Sin hallazgos de significado patológico.